Descripción de hallazgos: Árbol traqueobronquial principal permeable. Leve engrosamiento bronquial en ambos lóbulos inferiores. Tapones mucosos en lóbulos inferiores y lóbulo medio. Pulmones adecuadamente insuflados, sin imágenes de condensación. No se observan nódulos sospechosos. Tenue vidrio esmerilado subpleural asociado a nódulos centrolobulillares de distribución periférica de atenuación en vidrio esmerilado de 2 a 5 mm de diámetro, en ambos lóbulos inferiores, mayor a derecha. Nódulo sólido poligonal de 7 mm en el segmento lateral del lóbulo inferior izquierdo, con características linfonodo pulmonar. Nódulo calcificado de 7 mm en el LII, benigno. Superficies pleurales sin alteraciones. Corazón de tamaño normal. Calcificaciones coronarias. Leve derrame pericárdico. Grandes vasos mediastínicos de calibre normal. Ateromatosis aórtica fisura aórtica. Tres adenopatías epipericárdicas derechas de hasta 7 mm. No se observan linfonodos mediastínicos mayores de 10 mm. Linfonodos calcificados paratraqueales e hiliares izquierdos. Hernia hiatal por deslizamiento. Esqueleto torácico sin lesiones de aspecto agresivo. Cambios degenerativos de la columna dorsal. Secuela de fractura costales derechas. Nódulos tiroideos bilaterales de hasta 13 mm. Persiste severa ascitis en segmentos visibles del abdomen.
Impresión diagnóstica: Hallazgos sugerentes de leve bronquiolitis infecciosa en lóbulos inferiores. Considerar etiología aspirativa. Adenopatías epipericárdicas, inespecíficas. Leve derrame pericárdico. Ateromatosis aortocoronaria y supraaórtica. Nódulos tiroideos.